Informe de TC de tórax

Descripción de hallazgos:
Árbol traqueo bronquial principal permeable. Engrosamiento bronquial difuso. Escasas secreciones traqueales. Enfisema centrolobulillar confluente y paraseptal sustancial de predominio en lóbulos superiores, estable. No han aparecido nuevos nódulos ni opacidades en vidrio esmerilado. Persisten sin cambios los nódulos sólidos en el pulmón derecho y en la base izquierda, sin cambios (imágenes 77, 220 y 231). Opacidades nodulares de morfología triangular, con aspecto de linfonodos intrapulmonares tampoco muestran cambios. Se han resuelto prácticamente la mayoría de los nódulos en vidrio esmerilado centroacinares descritos en examen previo (p.ej. aquellos que eran visibles en segmento basal posterior derecho en imágenes 184 y 228 del estudio anterior). No han aparecido nuevos nódulos pulmonares. No se identifica imágenes de condensación. No se observa derrame pleural. Pericárdio fino. Corazón de tamaño normal. Stent en arteria CD. Grandes vasos mediastínicos de trayecto y calibre normal. Ateromatosis aortocoronaria. Linfonodos hiliares y mediastínicos de tamaño normal Esqueleto torácico sin lesiones traumáticas ni destructivas. Pequeña hernia hiatal por deslizamiento.

Impresión:
Control de histiocitosis de células de Langerhans, estable. Actualmente existe escaso compromiso nodular, lo cuales se mantienen sin cambios. Resolución significativa de los nódulos en vidrio esmerilado bilaterales. Enfisema pulmonar estable. Ateromatosis aortocoronaria.